Hallazgos: Se contrastó adecuadamente tanto la aorta como el territorio arterial pulmonar. La aorta torácica es de calibre normal, presentando placas de ateromas parcialmente calcificadas en el segmento ascendente y arco de carácter leve y sin areas ulceradas. Troncos supra aórticos de calibre y trayecto normal, en particular las arterias subclavias son ampliamente permeables y sin alteraciones parietales. La arteria pulmonar se ve aumentada de calibre a nivel del tronco hasta 34 mm, demostrando adecuada permeabilidad hasta el nivel subsegmentario de las ramas intrapulmonares. El corazón se ve aumentado de tamaño, especialmente la aurícula izquierda, la cual mide 6 x 6.5 cm. El drenaje de las venas pulmonares es habitual hacia la aurícula izquierda. No se observa trombos intracavitarios. Pericardio fino y sin derrame. Cerclaje de alambre esternal, consolidacion ósea madura de la esternotomía. No observo contacto de estructuras vasculares con el esternón siendo la más cercana la arteria coronaria derecha que se encuentra a aproximadamente 3 mm de la cuarta asa de alambre. Linfonodo paratraqueal anterior de 12 mm de diámetro. El árbol tráqueo bronquial principal se ve permeable, no hay aéreas de consolidación ni signos de fibrosis pulmonar, escasas áreas parcheadas de disminución de la atenuación que pueden corresponder a atrapamiento aéreo en el parénquima pulmonar.
Impresión: Control de insuficiencia mitral, importante aumento de tamaño de la aurícula izquierda y signos de hipertensión pulmonar en este contexto. Adenopatía mediastínica aislada posiblemente reactiva. Leve ateromatosis del arco aórtico.